Informe de TC de tórax
Hallazgos: Árbol traqueo bronquial permeable. Grandes vasos mediastínicos y sus principales ramas de calibre y trayecto conservado. Se observan ateromas calcificados a nivel de la aorta descendente y válvula aórtica. Cámaras cardiacas de amplitud conservada. No se observan linfonodos aumentados de tamaño a nivel mediastínico. A nivel del hilio derecho se observa una adenopatía. Se observa foco de condensación y algunos focos satélites adyacentes con halo de vidrio esmerilado a nivel del segmento anterior y posterior del lóbulo superior derecho y a nivel del segmento lateral del lóbulo medio, sin evidenciarse cisura menor. Opacidades lineales en ambas bases pulmonares impresionan corresponder a atelectasias. No se observa derrame pleural ni neumotórax. A nivel del segmento inferior de la língula se observa una bula de aproximadamente 22 mm de diámetro.
Impresión diagnóstica: Condensaciones descritas en pulmón derecho impresionan estar en el contexto de un foco neumónico. Bula a nivel del segmento inferior de língula.